TC DE TÓRAX

DESCRIPCIÓN DE HALLAZGOS:
Vía aérea principal permeable. No se observa imágenes de condensación. Pequeños nódulos pulmonares izquierdos menores de 3 mm y opacidad nodular paracisural izquierda alargada de 8 mm. de aspecto benigno. No se observa derrame pleural. Grandes vasos mediastínicos de calibre conservado. Corazón de tamaño normal. Moderado derrame pericárdico espontáneamente hiperdenso, de menor cuantía que en examen previo. No se observa imágenes que sugieran sangrado activo hacia el espacio pericárdico. Linfonodos mediastínicos de tamaño normal.

IMPRESIÓN:
Derrame pericárdico hemorrágico moderado, de menor cuantía que en examen previo, sin signos de sangrado activo.